TC de tórax

Hallazgos:
Examen técnicamente adecuado, con buena opacificación de la arteria pulmonar y sus ramas. No se observan defectos de llene en el árbol arterial pulmonar compatibles con trombos. Tronco de la arteria pulmonar de 27 mm de diámetro. Cámaras cardiacas de tamaño conservado, con relación VD/VI < 1. Pericardio sin alteraciones. Grandes vasos mediastínicos sin alteraciones. No se observan linfonodos mediastínicos aumentados de tamaño. Linfonodo hiliar derecho aumentado de tamaño. No se identifica derrame pleural. Vía aérea principal permeable, con discreto engrosamiento bronquial difuso bilateral. No se observan focos de condensación ni nódulos pulmonares mayores de 5 mm. Esqueleto torácico sin lesiones traumáticas ni destructivas evidentes. .

Impresión diagnóstica:
Sin evidencia de tromboembolismo pulmonar. Adenopatía hiliar derecha.